TC de tórax
Descripción de hallazgos: Árbol traqueo-bronquial principal permeable. Pulmones bien insuflados, sin imágenes de condensación. Nódulo de 5 mm en el segmento anterior del LSD y de 2 mm en el segmento basal lateral del LII, sin cambios significativos respecto a examen previo. No se observa derrame pleural. Corazón de tamaño normal. No se observa derrame pericárdico. Grandes vasos mediastínicos de trayecto y calibre normales. No se observan linfonodos mediastínicos ni hiliares aumentados de tamaño. Esófago dilatado, sin cambios respecto a examen previo. Esqueleto torácico sin alteraciones significativas.
Impresión: Nódulos pulmonares de naturaleza indeterminada, estables respecto a control previo.